Tomografía computada de tórax
Hallazgos: Vía aérea central principal permeable. Algunas secreciones en la tráquea. Tubo traqueal a 48mm de la carina, bien posicionado. Pulmones poco insuflados y con artefacto de movimiento, lo que limita la evaluación. Discreto aumento de atenuación del parénquima y algunas opacidades nodulares peribronquiales mal definidas en el segmento anterior de lóbulo superior derecho y del LM. Imágenes de condensación - atelectasia en los segmentos basales posteriores de lóbulos inferiores. Nódulos pulmonares de hasta 5 mm, algunos de morfología poligonal. Enfisema centroacinar aislado y leve paraseptal, con algunos quistes enfisematosos subpleurales mayores en ápices. Superficies pleurales y pericardio sin alteraciones. Corazón de tamaño normal. Vasos mediastínicos de calibre conservado. Adenopatía paraaórtica de 11 mm. Resto de los linfonodos del mediastino de tamaño conservado. Fractura conminuta del tercio medio de la clavícula derecha.
Impresión: Fractura conminuta clavicular derecha. Discreto aumento de atenuación del parénquima pulmonar y algunas opacidades nodulares mal definidas en lóbulo superior derecho y medio, pueden estar en contexto de contusión pulmonar en evolución o ser de origen inflamatorio. Imágenes de condensación o atelectasia en lóbulos inferiores. Leve enfisema pulmonar. Nódulos pulmonares indeterminados.